Hallazgos: Árbol traqueo-bronquial principal permeable. No se identifica imágenes de condensación ni nódulos mayores de 5 mm. Bandas atelectásicas bibasales. Leve ascenso del hemidiafragma derecho. Superficies pleurales y pericardio sin alteraciones. Corazón de tamaño normal. La arteria pulmonar mide 29 mm. Resto de los vasos mediastínicos de trayecto y calibre normales. Escasas placas ateromatosas calcificadas en el arco aórtico y aorta descendente. No se observa linfonodos mediastínicos aumentados de tamaño. Esqueleto torácico sin lesiones traumáticas ni infiltrativas evidentes.
Impresión: Sin evidencia de diseminación secundaria. Ateromatosis aórtica.